Tomografía computada de tórax
Descripción de hallazgos: Examen técnicamente adecuado, con opacificación de la arteria pulmonar y sus ramas. No se observan defectos de llene categóricos en el árbol arterial pulmonar compatibles con trombos. El tronco de la arteria pulmonar mide 29 mm de diámetro. Corazón de tamaño normal, con relación VD/VI menor a 1. Grandes vasos mediastínicos de calibre conservado. Placas ateromatosas aórticas parcialmente calcificada en arco y segmento descendente. Tenue calcificación en el origen de la arteria subclavia izquierda. Pericardio sin alteraciones. No se observa derrame pleural. Árbol traqueo-bronquial principal permeable. No se han agregado focos de condensación ni nódulos sospechosos. Persisten sin variación significativa en extensión o densidad, las opacidades en vidrio esmerilado difuso peribroncovascular, que predomina en las bases, asociado a retículo, bronquiectasias y bronquiolectasias por tracción. Este compromiso es relativamente simétrico y de distribución homogénea, acompañado de pérdida volumen de los lóbulos afectados. No se observa panalización. No se identifica linfonodos mediastínicos mayores de 10 mm. Dilatación esofágica distal. En el esqueleto torácico no se observan lesiones traumáticas ni destructivas evidentes.
Impresión: Examen sin signos de tromboembolismo pulmonar. Enfermedad pulmonar intersticial difusa, compatible con NSIP predominantemente fibrosa. Leve dilatación del tronco arteria pulmonar. Ateromatosis aórtica y de vasos supraaórticos. Resto sin cambios.